TC de tórax
Descripción de hallazgos: Árbol tráqueo-bronquial principal permeable. No se observa derrame pleural ni pericardico. No se observa neumotórax. Grandes vasos mediastínicos de trayecto y calibre normales. Pulmones sin imágenes de condensación ni nódulos. No se observa linfonodos mediastínicos aumentados de tamaño. Corazón de tamaño normal. Fractura de rasgo transverso, no desplazado, en apófisis transversa izquierda de L1 y de rasgo oblicuo en arco posterior de la 12 a costilla izquierda.
Impresión diagnóstica: Fracturas no desplazadas de apófisis transversa izquierda de L1 y 12` arco costal posterior izquierdo.